Informe de TC de tórax

Antecedentes:
Valvulopatía mitroaórtica en estudio.

Descripción de hallazgos:
Vía aérea principal permeable, divertículo traqueal posterolateral derecho, sin signos de complicación. Engrosamiento septal liso pulmonar bilateral, asociado a opacidades en vidrio esmerilado perihiliares, mayores en la língula. Pequeños focos de condensación peribroncovasculares en el segmento basal posterior del lóbulo inferior derecho. Enfisema pulmonar paraseptal y centrolobulillar leve. Leve derrame pleural bilateral. Pequeñas calcificaciones pleurales basales izquierdas, inespecíficas. Dilatación del tronco arteria pulmonar, mide 34 mm. Calcificaciones parietales en arco aórtico y aorta descendente abdominal, no se observan calcificaciones en la aorta ascendente. Pequeñas calcificaciones en el origen de la arteria braquiocefálica derecha Corazón aumentado de tamaño a expensas de las cámaras izquierdas. No se observa derrame pericárdico. Calcificación en el anillo mitral y en arterias coronarias. Muy tenue calcificación en el plano valvular aórtico. Adenopatías mediastínicas prevasculares, paratraqueales superiores e inferiores, subaórticas y subcarinales de hasta 16 mm. Sin lesiones óseas de aspecto agresivo.

Impresión:
Signos de edema pulmonar. Vidrio esmerilado bilateral que impresiona en contexto de edema pulmonar, parece menos probable origen inflamatorio. Pequeños focos de condensación en el lóbulo inferior derecho. Leve derrame pleural bilateral. Adenopatías mediastínicas. Dilatación de la arteria pulmonar. Ateromatosis aortocoronaria. Enfisema pulmonar.